Tomografía computada de tórax
Descripción de hallazgos: Tráquea y bronquios principales permeables. No se observan focos de condensación. Nódulo sólido de 3 mm localizado en el segmento basal posterior del lóbulo inferior derecho (Imagen 276), sin cambios respecto a imágenes del tórax en la tomografía del abdomen del año 2016. No se observa derrame pleural ni pericárdico. Corazón de tamaño normal. Grandes vasos mediastínicos de calibre conservado. Adenopatía de 10 mm axilar izquierda. No se observan linfonodos mediastínicos ni hiliares aumentados de tamaño. Hernia hiatal.
Impresión diagnóstica: Sin evidencia de diseminación torácica.